TC DE TÓRAX
DESCRIPCIÓN DE HALLAZGOS: En la cánula de traqueostomía bien posicionada. Tubo traqueal y bronquios principales permeables. Pulmones poco insuflados, atelectasia pasiva de lóbulos inferiores. Opacidad nodular de relleno alveolar en lóbulo superior derecho, no evidente en estudio previo (imagen 130). Derrame pleural bilateral, cuya cuantía ha disminuido a derecha con respecto a tomografía previa (17 de junio) a izquierda permanece estable. Corazón aumentado de tamaño. Moderada calcificación de la aorta torácica y arterias coronarias. Vía venosa subclavia bilateral, con extremo en aurícula derecha. Catéter de hemodiálisis yugular derecho, extremo en vena cava superior. Sonda enteral por esófago torácico con extremo hacia el estómago. Drenaje multi propósito en hipocondrio derecho con extremo en partes blandas de pared torácica del flanco derecho, sin relación a la cavidad pleural.
IMPRESIÓN: Foco de condensación nodular del lóbulo superior derecho no evidente estudio previo. Derrame pleural bilateral, atelectasia de lóbulos inferiores y región posterior de ambos campos pulmonares. Disminución del derrame pleural derecho. Ateromatosis aortocoronaria.